TC de tórax
Hallazgos: Árbol tráqueo-bronquial principal permeable. Grandes vasos mediastínicos de trayecto y calibre normal. Pulmones bien insuflados, sin imágenes de condensación. Nódulo adosado a la pleura de 6 mm en segmento basal posterior del LII. Granuloma calcificado basal posterior izquierdo. No se observan otros nódulos mayores a 4 mm. No se observa derrame pleural. No se observan linfonodos mediastínicos aumentados de tamaño. Corazón de tamaño normal. Nódulo tiroideo izquierdo de 10 mm
Impresión: Linfonodo intrapulmonar basal izquierdo Nódulo tiroideo izquierdo.